Tomografía computada de tórax
Hallazgos: Examen técnicamente adecuado, con buena opacificación de la arteria pulmonar y sus ramas. No se observan defectos de llene en el árbol arterial pulmonar compatibles con trombos. Tronco de la arteria pulmonar de 21 mm de diámetro. Cámaras cardiacas de tamaño conservado, con relación VD/VI < 1. Grandes vasos mediastínicos sin alteraciones. Ateromatosis cálcica de la aorta y troncos supra-aórticos. No se observan linfonodos mediastínicos aumentados de tamaño. Focos de engrosamiento pleural parcialmente calcificadas de distribución preferentemente ántero-laterales del hemitórax izquierdo, de aspecto inespecífico. No se identifica derrame pleural. Pericardio sin alteraciones. Árbol traqueo-bronquial principal permeable. No se observan imágenes de condensación ni nódulos. Moderada cantidad de enfisema paraseptal y centrolobulillar de predominio de lóbulos superiores. Esqueleto torácico sin lesiones traumáticas ni destructivas evidentes.
Impresión: Examen sin evidencias de tromboembolismo pulmonar. Enfisema pulmonar. Focos de engrosamiento pleural parcialmente calcificados. Ateromatosis de aorta y troncos supra-aórticos.